TC DE TÓRAX
DESCRIPCIÓN DE HALLAZGOS: Árbol traqueo-bronquial principal permeable. Extenso enfisema centrolobulillar confluente, de predominio en los lóbulos superiores. No han aparecido imágenes de condensación. Atelectasia parcial del lóbulo inferior izquierdo, de menor cuantía. Leve derrame pleural izquierdo leve, sin lóculos, con mínimo componente cisural residual. Ya no es evidente el neumotórax laminar izquierdo. Se ha retirado tubo de drenaje pleural. Corazón de tamaño normal. No se observa derrame pericárdico. Tronco de la arteria pulmonar aumentado de calibre, mide 43 mm. Ateromatosis calcificada aortica. Menor calibre de la vena yugular interna izquierda, posiblemente en contexto secuelar de trombosis. No se observan linfonodos mediastínicos mayores a 10 mm. No se observa gas ni colecciones líquidas en el mediastino. Ha disminuido enfisema de partes blandas de la pared torácica izquierda. Catéter central derecho con extremo distal en la unión cavo atrial. Esófago con contenido de retención. Resto sin cambios significativos.
IMPRESIÓN: Sin signos de colección mediastínica. Atelectasia basal izquierda y leve derrame pleural ipsilateral, de menor cuantía. Leve enfisema partes blandas de la pared torácica izquierdo. Resto del estudio sin cambios.